INFORME DE TC DE TÓRAX

HALLAZGOS:
Extenso neumotórax a izquierda. Fracturas costales desde la segunda a la octava. Vasos mediastínicos principales de configuración habitual. No se observan linfonodos mediastínicos aumentados de tamaño. Árbol traqueo bronquial principal, permeable. Pulmones hipoinsuflados, en especial el izquierdo muestra marcados signos de disminución de volumen. No se identifican focos de condensación pulmonar. Se observan algunas áreas de mayor densidad, que pudieran corresponder a focos de contusión pulmonar. Derrame pleural a izquierda, con coeficientes de atenuación cercanos a 30 HU. Moderado enfisema de las partes blandas en la pared torácica anterior, lateral izquierda y hacia la región cervical ipsi lateral.

IMPRESIÓN:
Múltiples fracturas costales a izquierda, asociado a importante neumotórax ipsi lateral y moderado enfisema de las partes blandas según lo descrito. Derrame pleural a izquierda, que por su densidad y antecedente traumático puede corresponder a hemotórax. Opacidades pulmonares adyacentes a los sitios de fracturas costales, compatibles con focos de contusión pulmonar.